Informe de TC de tórax

Antecedentes:
Cáncer de ovario IV. Se compara con examen de febrero de 2018.

Hallazgos:
Vía aérea principal permeable. No se observa focos de condensación. Nódulos pulmonares sólidos bilaterales de distribución aleatoria, los de mayor tamaño con leve retracción del parénquima adyacente, estables en número y tamaño, el mayor de 13 mm en el lóbulo medio. No se observa derrame pleural. Hernia diafragmática posterior derecha con contenido adiposo. Grandes vasos mediastínicos permeables. Placas de ateroma parcialmente calcificadas aórticas y en el origen de los troncos supraaórticos. Reservorio quimioterapia en región pectoral anterior derecha, con extremo distal de catéter en aurícula derecha. Corazón de tamaño conservado, no se observa derrame pericárdico. Hernia hiatal, con fondo gástrico ascendido el tórax. Pequeños nódulos hipodensos tiroideos bilaterales. Esqueleto torácico sin lesiones de tipo infiltrativo.

Impresión diagnóstica:
Nódulos pulmonares bilaterales, estables. Ateromatosis aórtica. Hernia hiatal. Nódulos tiroideos.